Tomografía computada de tórax
Hallazgos: Vía aérea central permeable. Múltiples opacidades parcheadas en vidrio esmerilado de distribución predominantemente periférica que comprometen todos los lóbulos pulmonares con excepción del LM. Se asocian a focos de condensación en banda predominantemente peribroncovasculares que comprometen todos los lóbulos excepto LSI, y que determinan distorsión de la arquitectura, con retracción de las cisuras, disminución de volumen del LSI y língula, con algunas dilataciones bronquiolares. Superficies pleurales y pericardio sin alteraciones. Corazón de tamaño normal. Grandes vasos mediastínicos de trayecto y calibre normal. No se observa adenopatías mediastínicas. Disminución de la densidad hepática en forma difusa. No se observa lesiones óseas de aspecto agresivo.
Impresión: Hallazgos pulmonares altamente sugerentes de neumonía por COVID-19, con focos de condensación que determinan distorsión de la arquitectura pulmonar, lo que pudiera reflejar signos de organización. Esteatosis hepática difusa.